Informe de TC de tórax

Descripción de hallazgos:
Vía aérea principal permeable. Se ha retirado el tubo de traqueostomía. Leve menor tamaño de la condensación- atelectasia del segmento posterior del lóbulo superior derecho y de la del segmento superior del lóbulo inferior derecho. Bandas parenquimatosas y pequeños focos de relleno alveolar peribronquiales bilaterales, mayores en el lóbulo superior derecho, asociados a leve dilatación bronquial, sin cambios. Significativa reducción del derrame pleural a derecha, actualmente laminar. Corazón de tamaño normal. No se observa derrame pericárdico. Calcificaciones coronarias. Grandes vasos mediastínicos de calibre normal. Algunas placas parietales calcificadas en arco aórtico y aorta descendente. Adenopatías retrotraqueal y paratraqueal inferior derecha de hasta 11 mm. Sonda de enteral con extremo distal infradiafragmático. Catéter central con extremo distal en aurícula derecha vía vena cava inferior. Fractura impactada del segundo arco costal anterior derecho y fractura levemente cabalgada no consolidada del tercer arco costal anterior derecho. Fractura con acuñamiento de la plataforma superior de T12.

Impresión:
Leve menor tamaño de los focos de condensación descritos en estudios previos. Derrame pleural laminar derecho. Adenopatías mediastínicas derechas. Resto sin cambios significativos.